TC de tórax

Descripción de hallazgos:
Examen técnicamente adecuado, con buena opacificación de la arteria pulmonar y sus ramas. No se observa defectos de llene en el árbol arterial pulmonar compatibles con trombos. Tronco de la arteria pulmonar de 19 mm de diámetro. Cámaras cardíacas de tamaño conservado, con relación VD/VI < 1. Grandes vasos mediastínicos permeables, de calibre normal. No se identificaron adenopatías. No se observa derrame pleural ni pericárdico. Vía aérea principal permeable. Opacidad nodular en vidrio esmerilado de 8 mm (imagen 78) en el segmento apical del LSD. Pequeño nódulo de 3 mm (imagen 170) en segmento superior del LID. Nódulo sólido 5 mm (imagen de 225) en segmento basal lateral del LII. Imagen quística aérea de 7 mm en el segmento anterior del lóbulo superior derecho. No se observa lesiones óseas traumáticas ni destructivas. Quiste renal derecho de 11 mm.

Impresión:
Examen sin evidencia de tromboembolismo pulmonar. Nódulo subsólido en el LSD y pequeños nódulos sólidos bilaterales, de naturaleza indeterminada. Se sugiere controlar en 6 a 12 meses.